TC de tórax

Hallazgos:
Se ha retirado el tubo endotraqueal. Tráquea y bronquios principales permeables. Pulmones en espiración y con artefactos de movimiento que deterioran la calidad imagen. En estas condiciones no se identifican condensaciones evidentes ni nódulos sospechosos. Pequeñas bandas atelectásicas en ambas bases. No se observa derrame pleural ni neumotórax. Corazón de tamaño normal. No hay presencia de derrame pericárdico. Calcificaciones en vasos coronarios y en arteria subclavia izquierda. Leve dilatación del tronco de la arteria pulmonar , mide 31 mm. Pequeño trombo adherido a la pared en vena yugular derecha. Catéter venoso subclavio derecho con extremo distal en aurícula derecha. No se aprecian adenopatías hiliares, mediastínicas ni axilares. Fracturas de arcos costales anterolaterales bilaterales de aspecto reciente , algunas cabalgadas a izquierda. Sonda enteral avanzada al abdomen.

Impresión:
No se identifican focos de condensación. Adenomatosis coronaria y de troncos supraaórticos. Leve dilatación del tronco arterial pulmonar. Trombo parcial en vena yugular derecha. Fracturas costales bilaterales de aspecto reciente.